Tomografía computada de tórax
Descripción de hallazgos: Vía aérea principal permeable. Bronquiectasias cilíndricas en lóbulos superiores, segmento medial del LM y basales de los lóbulos inferiores. Opacidades en vidrio esmerilado y algunos pequeños focos de condensación bilaterales, de distribución parcheada, peribroncovascular y periférica, con discreto predominio basal, algunos de estos con morfología en "halo reverso". Se asocia a escaso retículo basal subpleural y a aisladas bronquiolectasias por tracción en el segmento basal posterior del lóbulo inferior izquierdo. Nódulo de 6 mm en la língula. No se identifica derrame pleural. Corazón de tamaño normal. No se observa derrame pericárdico. Calcificación lineal en el aspecto anterior del pericardio. Grandes vasos mediastínicos de calibre normal. Adenopatía paratraqueal inferior derecha de 11 mm. No se observa lesiones óseas de aspecto destructivo. Fracturas antiguas bilaterales de algunos arcos costales anteriores y de elementos posteriores de los niveles T4 a T7. Foco de enostosis en séptimo arco lateral izquierdo.
Impresión diagnóstica: Enfermedad pulmonar difusa con mínima fibrosis, según lo descrito, cuyas características sugieren una neumonía organizada, compromiso pulmonar que es infrecuente en AR. Bronquiectasias bilaterales. Adenopatía paratraqueal inferior derecha. Fina calcificación pericárdica.